INFORME DE TC DE TÓRAX

HALLAZGOS:
Tráquea y bronquios principales permeables de calibre conservado. Parénquima pulmonar de estructura normal sin focos de condensación. Nódulo en el segmento posterior del lóbulo inferior izquierdo de 5 mm., de aspecto sólido. No se observa derrame pleural. Se identifican atelectasias bibasales. Grandes vasos de trayecto conservado. La aorta ascendente de calibre normal alto mide 40 mm. y la aorta descendente mide 25 mm. El tronco de la arteria pulmonar mide 25 mm. Calcificaciones parietales en la aorta y en el origen de los vasos arteriales braquio cefálicos. Corazón de tamaño normal. Pericardio sin alteraciones. Linfonodos mediastínicos, hiliar y parietales normales.

IMPRESIÓN:
Nódulo pulmonar en el lóbulo inferior izquierdo de aspecto indeterminado. Leve dilatación de aorta ascendente. Aterosclerosis aortica y ramas braquiocefálicas.